TC de tórax
Hallazgos: Vía aérea principal permeable. Las áreas de vidrio esmerilado parcheadas bilaterales de predominio basal y periférico permanecen en general estables, salvo pequeñas áreas nuevas en la periferia del lóbulo superior derecho, LM y lóbulos inferiores. Se ha resuelto pequeño foco de condensación del segmento lingular inferior. No han aparecido nuevos focos de condensación, neumotórax ni derrame pleural. Corazón y vasos del mediastino sin alteraciones. No se observaron adenopatías ni lesiones óseas.